Informe de TC de tórax

Hallazgos:
El árbol arterial pulmonar se aprecia bien representado con uso de contraste endovenoso. No se observan defectos de llene que sugieran tromboembolismo pulmonar. El tronco de la arteria pulmonar es de calibre normal. Cavidades derechas de tamaño conservado. Linfonodos mediastínicos de tamaño normal. En el parénquima pulmonar persisten los nódulos cavitados visualizados en tomografía previa. No se observan otros nódulos. Leve neumotórax derecho. Hay un tubo de drenaje pleural que ingresa por la región antero lateral del tórax y se dirige hacia superior y cuyo extremo se encuentra a la altura del tronco arterial braquiocefálico. Importante enfisema subcutáneo y neumomediastino en la región superior.

Impresión diagnóstica:
Examen negativo para tromboembolismo pulmonar. Leve neumotórax derecho. Tubo de drenaje pleural bien situado. Lesiones pulmonares sin cambios significativos al comparar con estudio previo. Importante enfisema subcutáneo. Neumomediastino.